Informe de TC de tórax

Hallazgos:
Vía aérea principal permeable. Discreto engrosamiento de las paredes bronquiales bilateral. No se observa focos de condensación. Atelectasia subsegmentarias en língula. Leve enfisema paraseptal y centrolobulillar bilateral, de predominio en los lóbulos superiores. Nódulo de 4 mm en segmento medial del lóbulo medio. Nódulos de 2 y 5 mm en segmento basal lateral del lóbulo inferior derecho. Nódulo subpleural de 6 mm en segmento superior del lóbulo inferior izquierdo. No se observa derrame pleural. Grandes vasos mediastínicos de calibre conservado. Finas calcificaciones en arteria subclavia izquierda. Corazón de tamaño normal. Linfonodos mediastínicos de tamaño normal.

Impresión:
Enfisema pulmonar. Nódulos pulmonares bilaterales de naturaleza indeterminada.